TC DE TÓRAX
DESCRIPCIÓN DE HALLAZGOS: Árbol tráqueo-bronquial principal permeable. Pulmones bien insuflados, sin imágenes de condensación. Múltiples áreas de atenuación en vidrio esmerilado biapicales, mas marcadas en el lóbulo superior izquierdo. No se observa derrame pleural. No se observa linfonodos mediastínicos aumentados de tamaño. Grandes vasos mediastínicos de trayecto y calibre normal. El tronco de la arteria pulmonar mide 26 mm. Corazón de tamaño normal.
IMPRESIÓN: Áreas de opacidad en vidrio esmerilado, hallazgo inespecífico, pudiera corresponder a bronquiolitis respiratoria.